Hallazgos: Examen técnicamente adecuado, con buena opacificación de la arteria pulmonar y sus ramas. No se observan defectos de llene en el árbol arterial pulmonar compatibles con trombos. Tronco de la arteria pulmonar de 29 mm de diámetro. Aumento del tamaño cardíaco, con relación VD/VI < 1. Grandes vasos mediastínicos sin alteraciones. Placas ateromatosas calcificadas en el cayado y aorta descendente. No se observan linfonodos mediastínicos aumentados de tamaño. Pericardio sin alteraciones. Leve derrame pleural bilateral, asociado a atelectasias subsegmentarias en las porciones posteriores de ambos campos pulmonares. Árbol traqueo-bronquial principal permeable. Numerosos artefactos de movimiento, que impiden evaluar correctamente el parénquima pulmonar. En estas condiciones se identifican múltiples focos de relleno alveolar en los segmentos apical del lóbulo superior derecho, anterior de lóbulo superior izquierdo, basal anterior del lóbulo inferior izquierdo y en segmentos del lóbulo inferior derecho. No se identifican nódulos sospechosos mayores 6 mm. Esqueleto torácico sin lesiones traumáticas ni infiltrativas evidentes.
Impresión: Examen sin evidencias de tromboembolismo pulmonar. Múltiples focos de relleno alveolar en ambos campos pulmonares Leve derrame pleural bilateral, con atelectasias pasivas subsegmentarias en las porciones posteriores de ambos campos pulmonares. Cardiomegalia. Ateromatosis aórtica.